ANTECEDENTES. Posible tromboembolismo. Se obtuvo adecuada opacificación del territorio arterial pulmonar. El tronco de la arteria pulmonar es de calibre normal (2.7 cm) se demostró permeabilidad hasta el nivel subsegmentario. Derrame pleural bilateral de leve cuantía, atelectasia pasiva de los segmentos basales de los lóbulos inferiores. La aorta torácica presenta dilatación del arco hasta 3.6 cm, tanto en la posición ascendente como descendente son de calibre normal. No se observa flap de disección ni hematoma mural. Corazón de tamaño normal. No observo derrame ni engrosamiento pericárdico. No observo neumotórax.

IMPRESIÓN:
Sin evidencias de tromboembolismo pulmonar actual. Dilatación leve del arco aórtico. Leve derrame pleural y atelectasia bibasal.